Descripción de hallazgos: Examen limitado por arterfacto de movimiento. Arbol traqueobronquial principal permeable. No se observa signos sugerentes de fibrosis pulmonar. No se observa focos de condensación. No se observa derrame pleural. Aorta ascendente dilatada. Aplastamiento de los cuerpos vertebrales D9, D10 y L1.